Informe de TC de tórax

Descripción de hallazgos:
Masa pulmonar ubicada en el segmento posterior del LSD, de 52 x 45 mm, de mayor tamaño que examen previo, la que contacta la pared torácica en al menos 4 cm, compromete el bronquio del segmento posterior del LSD y comprime parcialmente el bronquio lobar superior derecho, sin compromiso aparente de bronquio principal. No se observa compromiso de estructuras mediastínicas. No se observa derrame pleural. Leve engrosamiento de septos interlobulillares del LSD. Enfisema paraseptal y centrolobulillar, predominantemente en LSD. Grandes vasos mediastínicos de trayecto y calibre normal. Linfonodo paratraqueal derecho de 13 mm de diámetro menor, de leve mayor tamaño que en examen previo. Corazón de tamaño normal. Tornillos transpediculares en vértebras T9 y T10.

Impresión diagnóstica:
Masa pulmonar y adenopatía mediastínica de mayor tamaño que examen anterior. Enfisema pulmonar